Tomografía computada de tórax
Hallazgos: Se obtuvo buena representación del tronco y las ramas de la arteria pulmonar. Se observan trombos en las arterias segmentarias anterior y posterior del lóbulo superior, medial del lóbulo medio, superior, posterior y lateral del lóbulo inferior derecho. También en la anteromedial del lóbulo inferior izquierdo. El calibre del tronco de la arteria pulmonar alcanza 2,4 cm. La relación entre el diámetro del ventrículo derecho y el ventrículo izquierdo es menor a 1. No se observa derrame pericárdico ni derrame pleural. A nivel del parénquima pulmonar no observo focos de condensación. Se observan leves fenómenos hipoventilatorios en los aspectos posteriores de ambas bases. El calibre de las arterias bronquiales se encuentra dentro de lo normal. Pequeñas placas ateromatosas calcificadas del arco aórtico.
Impresión: TEP multisegmentario bilateral.